Descripción de hallazgos: Examen técnicamente adecuado, con buena opacificación de la arteria pulmonar y sus ramas. Defecto de llene periférico focal en la arteria para el segmento basal posterior del lóbulo inferior izquierdo, visualizado desde el estudio de junio de 2015. Tronco de la arteria pulmonar de 27 mm de diámetro. Cámaras cardíacas de tamaño conservado, con relación VD/VI menor a 1. Grandes vasos mediastínicos de trayecto y calibre conservados. Calcificaciones parietales en la raíz aórtica y arterias coronarias. Atelectasia subsegmentarias bibasales, en língula y lóbulo medio. No se observa linfonodos mediastínicos aumentados de tamaño. No se observa derrame pleural ni pericárdico. Pequeña calcificación de la pleura parietal diafragmática derecha de 3 mm. Árbol traqueo-bronquial principal permeable. Leve engrosamiento de paredes bronquiales. Trazas de enfisema centrolobulillar. No se identifica nódulos pulmonares sospechosos. Tiroides de tamaño conservado, con nódulo hipodenso de 6 mm el lóbulo tiroideo izquierdo. Fractura por insuficiencia del cuerpo vertebral T7, con disminución de altura del aspecto anterior de aproximadamente un 30%.
Impresión: Defecto de llene periférico de arteria del segmento basal posterior del lóbulo inferior izquierdo estable desde el estudio de junio de 2015 que impresiona en contexto de TEP crónico. Ateromatosis aortocoronaria. Fractura por insuficiencia del cuerpo vertebral T7.